DESCRIPCIÓN DE HALLAZGOS: Árbol traqueo-bronquial principal permeable. No se observa imágenes de condensación. Atelectasias subsegmentarias en lóbulos inferiores. Nódulo pulmonar de 9 mm en segmento lingular de lóbulo superior izquierdo (imagen 178) Derrame pleural derecho laminar. No se observa derrame pericárdico. Corazón de tamaño normal. Ateromatosis cálcica de arterias coronarias. Grandes vasos mediastínicos de trayecto y calibre normales. Ateromatosis cálcica de aorta descendente y vasos supraaórticos. No se observa linfonodos mediastínicos mayores de 10 mm. Esqueleto torácico sin lesiones traumáticas ni infiltrativas evidentes. Catéter venoso yugular derecho con extremo distal insinuado en vena cava superior. Engrosamiento parietal del esófago proximal.
IMPRESIÓN: Nódulo pulmonar izquierdo de naturaleza indeterminada. Derrame pleural derecho laminar. Atelectasias subsegmentarias en lóbulos inferiores. Ateromatosis aorto coronaria y de vasos supraaórticos. Engrosamiento parietal del esófago proximal. Evaluar en forma dirigida.